Tomografía computada de tórax
Descripción de hallazgos: Tráquea y bronquios principales impresionan permeables. Atelectasia del lobulo inferior derecho y del segmento lateral del lóbulo medio. Pequeños focos parcheados de vidrio esmerilado en língula de menor cuantía con respecto al estudio previo. Bandas pleuroparenquimatosa en lóbulo superior derecho y língula de aspecto cicatricial. No se observan focos de condensación pulmonar. Derrame pleural bilateral mayor a derecha, en este último se encuentra loculado en el lóbulo inferior derecho. Corazón impresiona de tamaño normal. Grandes vasos mediastínicos sin alteraciones. Extensa ateromatosis aórtica y coronaria. Adenopatías paratraqueales inferiores bilaterales e hiliares derecha. Osteoporosis difusa, con fracturas por aplastamiento de múltiples cuerpos vertebrales dorsales. No se observan lesiones óseas de aspecto agresivo. Hernia hiatal por deslizamiento con ascenso del fondo y cuerpo gástrico. Nódulo suprarrenal izquierdo de 14 mm y -20 UH, sin cambios.
Impresión diagnóstica: Atelectasia del lóbulo inferior derecho y segmento lateral del lóbulo medio. Derrame pleural bilateral mayor a derecha, este último con signos de organización. Adenopatías paratraqueales bilaterales e hiliares derechas. Ateromatosis aortocoronaria. Múltiples fracturas por aplastamiento de cuerpos vertebrales dorsales. Hernia hiatal. Nódulo suprarrenal izquierdo, sin cambios.